TC de tórax

Hallazgos:
Tráquea y bronquios principales permeables. Engrosamiento de las paredes bronquiales, especialmente en el LII, conalgunos fenómenos de impactación mucosa de la vía aérea distal. Disminución de volumen del pulmón izquierdo, principalmente a expensas del lóbulo inferior que además tiene menor densidad que el resto del parénquima y presenta menor número de estructuras vasculares. Áreas similares se identifican en los segmentos posterior de LSD y superior del LID. Cisura mayor derecha incompleta. No se observan focos de condensación. Áreas bilaterales de enfisema centrolobulillar y paraseptal. Atelectasia subsegmentaria basal posterior del lóbulo inferior izquierdo. Nódulo de 5 mm en segmento lateral del lóbulo medio (imagen 86). Dos pequeños nódulos calcificados en LSI, benignos. Superficies pleurales y pericardio sin alteraciones. Corazón de tamaño normal. Grandes vasos mediastínicos de calibre y trayecto conservado. Calcificaciones en vasos coronarios y supraaórticos. Como variante anatómica la arteria carótida izquierda nace de un tronco común con la arteria innominada. Linfonodos mediastínicos e hiliares de tamaño y características normales. Pequeña hernia hiatal por deslizamiento. Esqueleto torácico sin lesiones traumáticas ni infiltrativas evidentes.

Impresión:
Enfisema pulmonar. Pequeño nódulo pulmonar derecho de naturaleza indeterminada. Signos de bronquiolitis constrictiva del LII. Pequeña hernia hiatal.